Informe de TC de tórax
Hallazgos: Foco de condensación en el lóbulo inferior izquierdo, que capta en forma heterogénea el medio de contraste, con zonas hipodensas en su espesor. El árbol traqueo bronquial y en particular el bronquio del lóbulo inferior derecho se observan permeables. No se observa linfonodos mediastínicos aumentados de tamaño. Derrame pleural derecho de moderada cuantía. Pequeños focos de condensación intralobulillares en el lóbulo superior derecho.
Impresión: Las alteraciones descritas son compatibles con focos neumónicos.